Informe de TC de tórax

Hallazgos:
Examen técnicamente adecuado, con buena opacificación de la arteria pulmonar y sus ramas. No se observa defectos de llene en el árbol arterial pulmonar compatibles con trombos. Tronco de la arteria pulmonar de 26 mm de diámetro. Cámaras cardiacas de tamaño conservado, con relación VD/VI < 1. Calcificación del anillo mitral. Gran hernia hiatal, que contiene prácticamente todo el estómago, que presenta rotación órgano axial, también contiene parte del colon transverso y tejido adiposo mesentérico, desplaza el corazón hacia anterior. El resto de los grandes vasos mediastínicos presentan trayecto y calibre conservados. Placas ateromatosas parcialmente calcificadas en aorta. Árbol traqueo-bronquial principal permeable. Disminución del volumen pulmonar con atelectasia completa de los lóbulos inferiores. No se observa focos de condensación ni nódulos sospechosos. Moderado derrame pleural bilateral, con densidad de agua, sin signos de loculación. No se observa linfonodos mediastínicos aumentados de tamaño. Esqueleto torácico sin evidencia de lesiones traumáticas ni destructivas. Cambios degenerativos multisegmentarios e incurvación escoliótica de la columna dorsal de convexidad derecha. Fusión de cuerpos vertebrales lumbares. Catéter epicutáneo subclavio izquierdo con extremo distal en tronco venoso innominado. Signos de edema de la pared toracoabdominal. Líquido libre peritoneal y leve perihepático y en gotiera parietocólica izquierda. Nódulos hipodensos renales de aspecto quístico.

Impresión:
Examen sin evidencias de tromboembolismo pulmonar. Moderado derrame pleural bilateral. Atelectasia de lóbulos inferiores. Gran hernia hiatal, con signos de vólvulo órgano-axial gástrico. Ateromatosis aórtica.